TC de tórax

Hallazgos:
Tráquea y vía aérea principal permeable. Engrosamiento bronquial asociado a bronquiectasias cilíndricas y bronquiolectasias por tracción bilaterales, más evidentes a derecha. Pulmones de volumen conservado. Vidrio esmerilado parchado bilateral, asociado a retículo intralobulillar periférico, con relativo respeto de los recesos costofrénicos y mayor compromiso de en la región media y superiores. Algunas imágenes quísticas en el segmento basal medial del LII, sin panalización. En cortes en espiración, se observa atrapamiento aéreo de predominio en lóbulos superiores e inferiores. No se observan imágenes de condensación ni nódulos mayores de 4 mm. Superficies pleurales y pericardio sin alteraciones. Leve cantidad de líquido pericárdico. No se observa derrame pleural. Corazón de tamaño normal, con calcificaciones coronarias, en el plano valvular aortico y bicúspide. Grandes vasos mediastínicos de configuración normal. Aorta elongada. Calcificaciones parietales aorticas y de vasos supra-aórticos. Origen común del tronco braquicefálico derecho y arteria carótida común izquierda, como variante constitucional. Tronco de la arteria pulmonar de 30 mm. Linfonodos mediastínicos de tamaño conservado, con algunos calcificados subcarinales derechos. Esqueleto torácico sin lesiones infiltrativas ni traumáticas. Hemangioma vertebral. Hernia hiatal, sin signos de complicación. Nódulo tiroideo izquierdo de 6 mm.

Impresión diagnóstica:
Signos de enfermedad pulmonar fibrosante, patrón inconsistente con UIP. Entre los diagnósticos diferenciales considerar Neumonitis por Hipersensibilidad crónica. Valvulopatía aórtica. Atermatosis aórtica y coronaria. Hernia hiatal.